Tomografía computada de tórax
Hallazgos: Árbol traqueo-bronquial principal permeable. Pulmones sin imágenes de condensación. Nódulo pulmonar sólido de morfología poligonal de 5 mm en el segmento basal anterior del LID, sin cambios (imagen 187). Nódulos sólidos de 3 mm en el segmento basal lateral de LID (imagen 151) y en el LM (imagen 156), sin cambios. Nódulo calcificado en la língula de 3 mm, benigno (imagen 179). Se ha resuelto el derrame pleural bilateral. Corazón de tamaño normal. No se observa derrame pericárdico. Grandes vasos mediastínicos de trayecto y calibre normales. Las adenopatías prevasculares, subcarinales, periesofágicas e hiliares derechas han disminuido significativamente en número y tamaño, actualmente las visibles son menores de 10 mm. Persisten algunas adenopatías de hasta 11 mm paratraqueales superiores y cervicales bajas derechas. No se observan adenopatías en las cadenas mamarias internas. Regresión significativa de la masa - conglomerado adenopático paracardíaco derecho del mediastino anterior, actualmente mide 15 x 22 x 25 con escasas adenopatías de hasta 7 mm adyacentes. Esqueleto torácico sin lesiones destructivas ni infiltrativas evidentes. Catéter venoso yugulo -subclavio derecho, con extremo distal en vena cava superior.
Impresión: Significativa regresión de la masa - conglomerado adenopático paracardíaco derecho, así como de las adenopatías mediastínicas e hiliares. Resolución del derrame pleural bilateral. Nódulos pulmonares bilaterales, estables.